Tomografía computada de tórax
Hallazgos: En el territorio vascular pulmonar no se observan defectos de llene. El tronco de la arteria pulmonar principal mide 20 mm. Corazón de tamaño normal. La relación ventrículo derecho-ventrículo izquierdo es menor de 1. No se observan imágenes de trombos en las cavidades cardiacas. Aorta y troncos supraaórticos normales. Traquea y bronquios permeables y de calibre conservado. Gruesas calcificaciones en el segmento superior del lóbulo inferior derecho, benignas. No se observan nódulos pulmonares. Superficies pleurales normales.
Impresión: Examen sin evidencias de tromboembolismo pulmonar.